Tomografía computada de tórax
Hallazgos: Tráquea y vía aérea central permeables. Pulmones insuflados, presenta alteración difusa de la arquitectura caracterizado por opacidad reticular fina intra lobulillar, algunas bronquiectasias por tracción, que se distribuyen en la periferia de ambos campos con predominio basal, aunque con relativo respecto subpleural. No hay panal. No observo masas ni nódulos pulmonares sospechosos. El mediastino no muestra adenopatías, ganglio subaórtico de 8 mm. Calcificación severa de la aorta y coronarias. No observo lesión ósea destructiva torácica.
Impresión: Sin evidencia de diseminación torácica. Alteración pulmonar intersticial sugerente de neumonía intersticial no específica (NSIP). Ateromatosis aórtica y coronaria.